TOMOGRAFÍA COMPUTADA DE TÓRAX

HALLAZGOS:
Se compara con TAC previo del 10.11.2010. Actualmente no se observa derrame pleural. En el lóbulo inferior derecho se observa una cavidad aérea periférica de paredes anfractuosas, comunicada tanto con ramas bronquiales subsegmentarias, como con la cavidad pleural, constituyendo una fistula broncopleural. Persiste un neumotórax derecho de leve a moderada cuantía con un importante engrosamiento de la pleura visceral. La cavidad pleural se observa comunicada con el retroperitoneo. Se observa una amplia comunicación entre la cavidad pleural y el trayecto de un drenaje pleural previo el cual ha sido retirado. Los focos de condensación pulmonar han disminuido persistiendo sólo algunas imágenes lineales reticulares de aspecto residual. El árbol traqueo bronquial principal se observa permeable. No se observa linfonodos mediastínicos aumentados de tamaño. Cámaras cardiacas de tamaño normal.